TC de tórax

Hallazgos:
Árbol traqueobronquial principal permeable. Enfisema paraseptal leve de predominio superior. Nódulo de 6 mm, de morfología triangular en la base hemitórax izquierdo (imagen 269). Engrosamiento bronquial difuso con presencia de tapones mucosos. No se observan focos de condensación. Superficies pleurales y pericardio sin alteraciones. Corazón de tamaño normal. Grandes vasos mediastínicos de trayecto y calibre conservado. Como variante anatómica se observa nacimiento de ambas arterias coronarias desde el seno coronario izquierdo. Linfonodos mediastínicos de tamaño normal. Nódulo tiroídeo hipodenso de 7mm en lóbulo derecho. Esqueleto torácico sin lesiones de aspecto destructivo.

Impresión:
Pequeño nódulo basal izquierdo de aspecto benigno. Enfisema pulmonar leve.